TOMOGRAFÍA COMPUTADA DE TÓRAX

ANTECEDENTES CLÍNICOS:
Síndrome febril sin foco. Observación endocarditis versus foco profundo.

HALLAZGOS:
Árbol traqueobronquial principal permeable. No se identifican imágenes de condensación ni nódulos pulmonares sospechosos mayores de 3 mm. Granulomas calcificados bilaterales. Superficies pleurales y pericardio sin alteraciones. Corazón de tamaño normal. Grandes vasos mediastínicos de trayecto y calibre normales. Finas calcificaciones parietales aórticas. Pequeña adenopatía hiliar derecha de 12 mm, sin cambio de tamaño respecto estudio de noviembre de 2018. Restantes linfonodos mediastínicos de tamaño conservado. Esqueleto torácico sin lesiones de aspecto agresivo evidentes. Reservorio quimioterapia región pectoral derecha, con extremo distal del catéter en vena cava superior.

IMPRESIÓN:
Leve ateromatosis aórtica. Adenopatía hiliar derecha, sin cambios.